Descripción de hallazgos:
Árbol tráqueo-bronquial principal permeable. Grandes vasos mediastínicos de trayecto y calibre normal. Pulmones moderadamente insuflados, se observa atelectasia del lóbulo medio, con presencia de una bula de 13mm en su interior, y una atelectasia a nivel cisural izquierdo, no visualizo nódulos. Bronquiectasias cilindricas del LII. No se observa derrame pleural. Se observa linfonodos mediastínicos predominantemente paraaorticos y pretraquales el mayor de ellos mide 12 mm. Corazón de tamaño normal.

Impresión:
Presencia de linfonodos mediastínicos aumentados de tamaño, el mayor de ellos pretraqueal mide 12 mm. Atelectasias bilaterales.